TC DE TÓRAX

HALLAZGOS:
Árbol traqueo-bronquial principal permeable. Pulmones adecuadamente insuflados, sin imágenes de condensación ni nódulos sospechosos. Tenues opacidades nodulares en vidrio esmerilado en el segmento apical del lóbulo superior derecho, sin cambios respecto al estudio previo, inespecíficos. Moderado a severo enfisema centrolobulillar y paraseptal, de predominio en lóbulos superiores. Atelectasias subsegmentarias bibasales y de la língula. Superficies pleurales sin alteraciones. Corazón de tamaño normal. Leve derrame pericárdico. Calcificaciones coronarias. Grandes vasos mediastínicos de trayecto y calibre normales. Calcificaciones parietales aórticas. No se observan linfonodos mediastínicos ni axilares mayores a 10 mm. Esqueleto torácico sin lesiones infiltrativas ni traumáticas. Leves cambios degenerativos en columna dorsal. Cálculos calcificados en vesícula. Quiste hepático.

IMPRESIÓN:
Resolución de los focos de condensación y signos de bronquiolitis infecciosa visualizados en estudio previo. Moderado a severo enfisema pulmonar. Leve derrame pericárdico. Ateromatosis aortocoronaria. Colelitiasis.